Informe de TC de tórax

Hallazgos:
Vía aérea principal permeable. No se observan focos de condensación. No se observa derrame pleural. Grandes vasos mediastínicos de calibre conservado, con algunas placas de ateroma mixtas en aorta y tronco supraaórticos. Corazón de tamaño conservado. Calcificaciones en arterias coronarias. Linfonodos mediastínicos de tamaño normal. Signos de esófago entero anastomosis. Reservorio en pared torácica anterior izquierda, con catéter con extremo en vena cava superior. En el trayecto del catéter en la vena yugular izquierda se observa con hipodensidad distal y la vena innominada es de menor calibre que lo habitual, lo que sugiere una trombosis.

Impresión:
Examen sin evidencia de diseminación intratorácica de enfermedad de base. Ateromatosis cálcica aórtica, de troncos supraaórticos y de arterias coronarias. Posible trombosis en relación al catéter venoso izquierdo. Se sugiere el siguiente control en fase venosa del paso de contraste.